TC de tórax

Hallazgos:
Árbol traqueo-bronquial principal permeable. Pulmones adecuadamente insuflados, sin imágenes de condensación. Superficies pleurales y pericardio sin alteraciones. Grandes vasos mediastínicos de calibre normal. Linfonodos mediastínicos de tamaño normal. Corazón de tamaño normal Esqueleto torácico sin lesiones.

Impresión:
Examen sin hallazgos patológicos.